TOMOGRAFÍA COMPUTADA DE TÓRAX
DESCRIPCIÓN DE HALLAZGOS: Traquea y bronquios permeables, de calibre normal. No se observan focos de condensación ni nódulos mayores de 5 mm. Superficies pleurales normales, sin derrame. Aorta torácica y arteria pulmonar de calibre conservado. Corazón de tamaño normal. Linfonodos hiliares y mediastínicos de tamaño normal. No se identifican lesiones óseas. Leve rotación en sentido horario del cuerpo esternal que determina leve prominencia de uniones condrocostales derechas. No se observan masas ni procesos expansivos costales o de las partes blandas de la pared torácica. Tejido mamario normal.
IMPRESIÓN: Examen sin hallazgos significativos